Informe de TC de tórax
Hallazgos: Se logra adecuado contraste a nivel de arteria pulmonar y ramas segmentarias. No se observan defectos de llene sugerentes de trombos. Arteria pulmonar a nivel de la bifurcación de calibre normal. Cámaras cardiacas de tamaño normal, sin desviación de septo y con relación VD/VI menor a 1. Árbol tráqueo-bronquial principal permeable. Pulmones bien insuflados, se observan imágenes difusas en vidrio esmerilado en forma bilateral de predominio peribroncovascular y de lóbulos superiores asociado a engrosamiento del intersticio peribroncovascular y de septos. Leve a moderado derrame pleural bilateral asociado a atelectasia de segmentos basales posteriores. Grandes vasos mediastínicos de trayecto y calibre normal. Como variante se observa origen aórtico de la arteria vertebral izquierda. Algunas adenopatías mediastínicos paratraqueales inferiores y sub aorticas de hasta 11 mm.
Impresión: Examen negativo para tromboembolismo pulmonar. Opacidades en vidrio esmerilado y engrosamiento del intersticio axial y periférico sugerentes de distress respiratorio. Leve a moderado derrame pleural bilateral asociado a atelectasia de segmentos basales posteriores. Adenopatías mediastínicas.